TC de tórax
Hallazgos: Se obtuvo adecuada representación del territorio arterio-pulmonar con inyección de contraste endovenoso. El tronco de la arteria pulmonar es de calibre normal, alcanzando por 24 mm. No se observa defectos de llene hasta el nivel subsegmentario. La relación de diámetro entre ventrículo derecho y ventrículo izquierdo es menor a 1. Aorta torácica de calibre normal, con ateroma mixtos en el arco y la aorta descendente. Parénquima pulmonar muestra enfisema severo de distribución preferente centro-lobulillar y predominio en lóbulos superiores. Gruesas bandas parenquimatosas atelectásicas en ambos lóbulos inferiores. Derrame pleural bilateral de leve cuantía. Los cortes que incluyen abdomen muestran una alteración de la densidad del bazo, podría corresponder a una lesión isquémica.
Impresión diagnóstica: Examen sin evidencias de tromboembolismo pulmonar actual. Enfisema pulmonar severo. Atelectasia bibasal. Mínimo derrame pleural.